INFORME DE TC DE TÓRAX
HALLAZGOS: Árbol traqueo-bronquial principal permeable, con algunas secreciones en su lumen. Leve engrosamiento bronquial bilateral. Pulmones sin imágenes de condensación. Dos nódulos de 3 mm en los segmentos apical del lóbulo superior y superior del lóbulo inferior a derecha y otro de 2 mm en este último segmento. Densidades reticulares intralobulilares escasas en ambos lóbulos inferiores, inespecíficas. Superficie pleural y pericardio sin alteraciones. Lesión redondeada, de bordes algo nodulares, con densidad de partes blandas-líquido paravertebral izquierda, en relación a canales foraminales T1-T2 y T2-T3, bien delimitada, sin alteraciones del tejido circundante ni compromiso óseo evidente. Corazón de tamaño aumentado a expensas de cavidades auriculares. Extensas calcificaciones en anillo valvular mitral y plano válvula aórtico. Calcificaciones coronarias. Leve derrame pericárdico. Grandes vasos mediastínicos de calibre y trayecto normales. Placas ateromatosas calcificadas de pared aórtica y vasos supraaórticos, con compromiso de la raíz aórtica y aorta ascendente. Linfonodo paratraqueal derecho de 12 mm, inespecífico. Resto de linfonodos mediastínicos de tamaño menor a 10 mm, algunos calcificados. Esqueleto torácico sin lesiones.
IMPRESIÓN: Lesión nodular paravertebral dorsal superior izquierda, de posible origen neural. Se sugiere complementar estudio con RM de columna dorsal con contraste. Ateromatosis coronaria, de aorta y vasos supraaórticos, con compromiso leve de raíz aórtica y aorta ascendente. Signos de valvulopatía mitroaórtica. Cardiomegalia a expensas de cavidades auriculares. Leve derrame pericárdico. Pequeños nódulos pulmonares derechos de naturaleza indeterminada.